Hallazgos:
bronquio principal izquierdo con su lumen ocupado por material hipodenso, condensación atelectasica portobstructiva del campo pulmonar izquierdo. Extenso derrame pleural izquierdo que ha aumentado con respecto a examen anterior. Condensación del lobulo inferior derecho asociado a moderado derrame pleural el cual no ha variado significativamente, material hiperdenso de pleurodesis. Nódulo de 1.47 cm en el segmento superior del lobulo derecho sin variaciones. Grandes vasos mediastínicos de trayecto y calibre normal. Calcificaciones en coronarias y cayado de la aorta. Adenopat{ia paraesofagica, supraclavicular y cervical baja izquierdas sin variaciones. Vía venosa derecha en vena cava superior. Corazón de tamaño normal. No se observa derrame pericardico. Se advierte hipodensidad del pool sanguineo.

Impresión diagnóstica:
Condensación de todo el pulmon izquierdo de caracter postobstructivo, oclusion de bronquio principal izquierdo. Extenso derrame pleural izquierdo el que ha aumentado considerablemente con respecto a TC anterior. Derrame pleural derecho sin variaciones significativos. Nódulo pulmonar derecho sin Cambios. Adenopatía paraesofágica, supraclavicular y cervical baja izquierdas sin variaciones en relación a control anterior. Signos de anemia severa.